TOMOGRAFÍA COMPUTADA DE TÓRAX
HALLAZGOS: Árbol traqueobronquial permeable. Pulmones adecuadamente insuflados. Escasas opacidades en vidrio esmerilado en zonas dependientes bilaterales, de predominio en lóbulos inferiores, que han disminuido con respecto a examen previo. Nódulos sólidos de contornos lobulados que miden entre 2 a 22 mm, bilaterales periféricos, sin cambios significativos. Uno de ellos persiste cavitado, con paredes mas finas. Enfisema paraseptal leve. Grandes vasos mediastínicos de calibre conservado. Ateromatosis aórtica y coronaria leve. Corazón de tamaño conservado. Pericardio sin alteraciones No se observan linfonodos mediastínicos aumentados de tamaño. No se observan lesiones óseas destructivas en el esqueleto torácico. Espondilosis dorsal.
IMPRESIÓN: Nódulos pulmonares bilaterales sin cambios significativos en tamaño, compatibles con nódulos reumatoídeos. Opacidades en vidrio esmerilado sin caracteres de especificidad. Enfisema paraseptal leve.